Informe de TC de tórax

Descripción de hallazgos:
Tráquea y bronquios principales permeables. No se observan nódulos pulmonares. Bandas lineales de aspecto atelectásico basales bilaterales. Ateromatosis aórtica. Aorta ascendente mide 3.7 cm y la descendente 2.9 medido a nivel de la bifurcación de la arteria pulmonar. El tronco de la arteria pulmonar es de calibre normal. Ateromatosis de arterias coronarias. Corazón de tamaño normal. No se observan linfonodos hiliares o mediastínicos aumentados de tamaño. En abdomen se observa la vesícula biliar con contenido denso, lo que puede ser secundario a un estudio contrastado previo o bilis en lechada de cal.

Impresión:
Ateromatosis aórtica y de arterias coronarias. Bandas atelectásicas basales bilaterales.